Tomografía computada de tórax

Descripción de hallazgos:
Árbol traqueobronquial principal permeables, con secreciones endoluminales que se modifican posterior a la tos. No se observa foco de condensación. Nódulo de 3 mm en segmento apicoposterior de lóbulo superior izquierdo (imagen 69). No se observa nódulos de morfología sospechosa. Nódulos poligonales en cisura izquierda y lóbulo superior derecho, sugerentes de linfonodos intrapulmonares. Bandas atelectásicas subsegmentarias bibasales. No se observa derrame pleural ni pericárdico Corazón de tamaño conservado. Calcificación valvular aórtica. Grandes vasos mediastínicos de calibre conservado. Ateromatosis coronaria, aórtica y de vasos supraaórticos. No se observan linfonodos mediastínicos mayores de 10 mm. En el esqueleto torácico no se observan lesiones óseas destructivas. Cambios degenerativos dorsales. Tiroides aumentada de tamaño, con nódulo derecho calcificado de 16 mm. Pequeña hernia hiatal. Escaso tejido tímico en mediastino anterior, posiblemente hiperplasia. Densa calcificación mamaria derecha.

Impresión:
Ateromatosis aórtica, coronaria y de vasos supraaórticos. Bocio y nódulo tiroideo derecho. Pequeña hernia hiatal.